TC de tórax
Hallazgos: Adecuada opacificación de la arteria pulmonar y sus ramas, no identificando defectos de llenado compatible con trombos. Tronco de la arteria pulmonar de 26 mm de diámetro. Corazón de tamaño normal. Relación VD/VI < 1. No se observa derrame pericárdico. Grandes vasos mediastínicos de calibre y trayecto conservados. Catéter venoso subclavio derecho, con extremo distal en la vena cava superior. Mediastino normal. Vía aérea principal permeable. Enfisema paraseptal. Opacidad nodular de 8 mm en el segmento apical del lóbulo superior derecho (imagen 61,serie 2). Focos de condensación en el segmento apicoposterior de lóbulo superior izquierdo, adyacente a la cisura. Otro foco de condensación - atelectasia en el segmento lingular y en el segmento superior del lóbulo inferior derecho. Pequeños focos de condensación en el segmento posterior del lóbulo superior derecho y en el lóbulo superior izquierdo. No se observa derrame pleural. Esófago normal. Pared torácica sin alteraciones. Esqueleto sin lesiones infiltrativas.
Impresión: Examen sin evidencia de tromboembolismo pulmonar. Focos de condensación bilaterales, de aspecto inflamatorio - Infeccioso. Opacidad nodular apical derecha, inespecífica. Enfisema pulmonar.